Hallazgos: Bronquiectasias cilíndricas y quísticas en el lóbulo medio y segmento anterior del lóbulo inferior derecho. Una de las bronquiectasias se encuentra ocupada por una imagen nodular, de contornos bien definidos, algodonosa, de 22 x 15 mm, de baja densidad, que llena parcialmente la cavidad y que no varía con el uso de contraste endovenoso. El resto del parénquima pulmonar es de estructura normal. Superficies pleurales normales. Grandes vasos de configuración y calibre conservado. El tronco de la arteria pulmonar principal mide 25 mm. Placas de ateroma calcificadas en aorta y arterias coronarias. Calcificaciones en la válvula aórtica No se observan linfonodos mediastínicos aumentados de tamaño.
Impresión: Bronquiectasias quísticas y varicosas en el lóbulo medio y segmento anterior del lóbulo inferior derecho. La ocupación en el interior de una de las bronquiectasias puede corresponder a secreciones, coágulo y eventualmente un micetoma.